TC DE TÓRAX

HALLAZGOS:
Árbol tráqueo-bronquial principal permeable, con engrosamiento parietal bronquial bilateral. Grandes vasos mediastínicos de trayecto y calibre normal. Atelectasia del segmento anterior y subsegmentaria apicoposterior del lóbulo superior izquierdo, asociada a retracción pleural anterior e hiperinsuflación compensatoria del lóbulo inferior ipsilateral. Atelectasia subsegmentaria basal anterior derecha. Finas opacidades reticulares y calcificaciones en los segmentos basales de ambos lóbulos inferiores. Quiste de 11 mm, de paredes finas, en el segmento anterior del lóbulo superior derecho. No se observan imágenes de condensación ni nódulos. No se observa derrame pleural. Leve aumento de tamaño de linfonodos mediastínicos hasta 11 mm paratraqueal superior derecha y paratraqueal inferior izquierda. Corazón aumentado de tamaño.

IMPRESIÓN:
Enfermedad intersticial difusa bilateral, con discreta fibrosis. Atelectasia de los segmentos anterior y apicoposterior izquierdos, de aspecto secuelar. Adenopatías mediastínicas de aspecto inespecífico.